Informe de TC de tórax
Hallazgos: Protocolo de score de calcio, sospecha de estenosis aórtica severa versus pseudoestenosis, se compara con tomografía del 15 de agosto. Hallazgos. Vía aérea principal permeable. Persiste sin cambios significativos el foco condensación del segmento lateral del lóbulo medio periférico y el derrame pleural leve derecho, con atelectasia parcial del lóbulo inferior asociada. No han aparecido otros focos de condensación. Discreta cantidad líquido pericárdico. Ateromatosis aórtica y coronaria extensa. Finas calcificaciones en la aorta ascendente tubular. Corazón aumentado de tamaño. Calcificación del anillo mitral. Calcificaciones en los velos de la válvula aórtica, que dan un score de calcio de 1546 UA. No han aparecido adenopatías ni lesiones óseas.